TC de tórax
Descripción de hallazgos: Examen técnicamente adecuado, con buena opacificación de la arteria pulmonar y sus ramas. No se observan defectos de llene en el árbol arterial pulmonar compatibles con trombos. El tronco de la arteria pulmonar mide 22 mm de diámetro. El diametro de la aorta ascedente mide 32 mm, con una relación VD/VI < 1. Grandes vasos mediastínicos sin alteraciones. No se observan linfonodos mediastínicos aumentados de tamaño. Corazón de tamaño normal. Superficies pleurales y pericardio sin alteraciones. Árbol traqueo-bronquial principal permeable. No se identifican imágenes de condensación ni nódulos. Esqueleto torácico sin lesiones. Incidentalmente se identifica quiste de aspecto simple de 8 mm en el segmento II hepático
Impresión diagnóstica: Examen sin evidencias de tromboembolismo pulmonar.